INFORME DE TC DE TÓRAX

HALLAZGOS:
Examen técnicamente adecuado, con buena opacificación de la arteria pulmonar y sus ramas. No se observan defectos de llene en el árbol arterial pulmonar compatibles con trombos. Tronco de la arteria pulmonar de 27 mm de diámetro. Cámaras cardiacas de tamaño conservado, con relación VD/VI < 1. Resto de grandes vasos mediastínicos permeables, de calibre normal. Ateromatosis cálcica de aorta. Adenopatías mediastínicas a nivel paratraqueal inferior en forma bilateral, subcarinales y para aorticas de hasta 14 mm. Adenopatías hiliares bilaterales y cervicales inferiores. Engrosamiento pleural nodular asociado a derrame bilateral de mayor cuantia a derecha. Derrame pericárdico laminar. Árbol traqueo-bronquial principal permeable. Atelectasia completa del lóbulo medio e inferior derecho. Bronquiectasias y bronquiolectasias bilaterales por tracción. Patrón reticular bilateral de distribución predominantemente subpleural asociado a opacidades parchadas en vidrio esmerilado.Múltiples nódulos sólidos bilaterales de contornos espiculados y distribución a la azar, algunos presentan un centro necrótico y tienden a formar conglemerados de hasta 63 x 23 mm. Foco de fractura no agudo del arco posterior de la primera costilla derecha, sin consolidación avanzada.

IMPRESIÓN:
Examen sin evidencias de tromboembolismo pulmonar. Múltiples nódulos sólidos pulmonares bilaterales de aspecto neoplásico, considerar como primera posibilidad implantes secundarios de primario conocido (Ca de recto). Moderado derrame pleural bilateral asociado a engrosamiento pleural nodular de aspecto neoplásico. Adenopatías hiliares y mediastínicas bilaterales. Adenopatías cervicales inferiores. Atelectasia completa del lóbulo medio e inferior derecho. Signos de enfermedad pulmonar intersticial con elementos de fibrosis. Ateromatosis cálcica de aorta.